TOMOGRAFÍA COMPUTADA DE TÓRAX

HALLAZGOS:
Árbol traqueo bronquial principal permeable. Ha aparecido un nódulo solido, de 14 mm de diámetro aproximadamente, en región subpleural del segmento medial del lóbulo medio (imagen 77). Opacidad del LSI adyacente a un área irregular y calcificada en el borde mediastínico, ha aumentado de tamaño y se ha hecho continuo con esta área, mide hasta 9 mm de diámetro (imagen 64) y en estudio previo medía 4 mm de diámetro aproximadamente. El nódulo del segmento basal lateral del lóbulo inferior derecho permanece estable, actualmente mide 4 mm (imagen 97). Cambios postquirúrgicos y elementos de sutura en el segmento ápico posterior del lóbulo superior izquierdo. Bandas parenquimatosas de aspecto cicatricial en segmentos anterior del lóbulo superior derecho y superior del lóbulo inferior derecho, sin cambios respecto a estudio previo. No se observan imágenes de condensación ni de derrame pleural. Corazón de tamaño normal. Grandes vasos mediastínicos de trayecto y calibre normal No se observan linfonodos mediastínicos aumentados de tamaño. Gran hernia hiatal, con ascenso del estómago, colon transverso y parte del descendente y páncreas, sin signos de complicación. Esqueleto sin lesiones óseas destructivas.

IMPRESIÓN DIAGNÓSTICA:
Cambios post quirúrgicos bilaterales. Opacidad seudonodular cálcica en el lóbulo superior izquierdo que ha aumentado de tamaño. Nódulo pulmonar en el lóbulo medio que no estaba presente en estudio anterior. Nódulo basal derecho sin variaciones. Gran hernia diafragmática.